HALLAZGOS: Tráquea y bronquios principales permeables. Persisten nódulos pulmonares bilaterales de distribución al azar y predominan en los lóbulos inferiores, el de mayor tamaño mide 7 mm y se encuentra ubicado en lóbulo medio, no observo variaciones significativas de tamaño de estos nódulos descritos así como tampoco nuevos nódulos. Persiste enfisema de carácter leve No hay adenopatías ni masas mediastínicas, corazón y grandes vasos de calibre y trayecto conservados. No hay derrame pericárdico ni derrame pleural.
IMPRESIÓN: Control de nódulos pulmonares, estables. Leve enfisema.